TC de tórax
Hallazgos: Árbol traqueo-bronquial principal permeable. Foco de condensación en segmentos basales del lóbulo inferior izquierdo, con necrosis central, de menor extensión que en estudio previo. Regresión significativa de los focos de relleno alveolar parcheados bilaterales, no han aparecido nuevos focos. Enfisema paraseptal y centrolobulillar de predominio en lóbulos superiores. Engrosamiento septal inter e intra lobulillar, subpleural, mayor hacia los lóbulos inferiores. Derrame pleural bilateral, mayor izquierda, de menor cuantía que en estudio previo, no se demostró realce de las hojas pleurales. Corazón de tamaño levemente aumentado. Pericardio sin alteraciones. Calcificaciones coronarias moderadas. Grandes vasos mediastínicos de trayecto y calibre normales, permeables. Ateromatosis cálcica aórtica. Adenopatías mediastínicas prevasculares, paratraqueales superiores e inferiores, subcarinales e hiliares derechas de hasta 16 mm, sin cambios significativos.
Impresión: Control neumonía multifocal, con un área necrotizante basal izquierda, de menor extensión que en estudio previo. Moderado enfisema pulmonar. Derrame pleural bilateral, de menor cuantía que en estudio previo. Adenopatías mediastínicas e hiliares. Ateromatosis aorto-coronaria.